Tomografía computada de tórax

Hallazgos:
Adecuado contraste de la arteria pulmonar y sus ramas, no se observaron defectos de llenado que sugieran trombos. Tronco de la arteria pulmonar mide 31 mm. Corazón de tamaño normal. Mínimo derrame pericárdico. Calcificaciones en arterias coronarias. Aorta torácica permeable, con dilatación de la raíz y la porción ascendente hasta 41 mm. Leve dilatación de arterias bronquiales hasta 2 mm. Vena cava superior izquierda persistente drenando a seno coronario, como variante anatómica, no se observa vena cava superior a derecha. No se observa derrame pleural. No se identificaron adenopatías. Hernia hiatal por deslizamiento. Várices periesofágicas y perigástricas. Vía aérea principal permeable. Compromiso pulmonar multifocal caracterizado por vidrio esmerilado bilateral de distribución predominantemente periférica, en todos los lóbulos, que se acompaña de focos de condensación también de predominio periférico en la língula y lóbulos inferiores, el pulmón comprometido impresiona corresponder a alrededor de un 25%. No se identifica lesiones óseas de carácter agresivo. Hígado cirrótico.

Impresión:
Sin evidencias de tromboembolismo pulmonar. Neumonía multifocal con patrón altamente sugerente de Covid 19. Dilatación de la arteria pulmonar, de raíz aórtica y de aorta ascendente. Hernia hiatal. Ateromatosis coronaria. Leve derrame pericárdico. Cirrosis hepática y várices esofagogástricas.